Tomografía computada de tórax
Hallazgos: Válvula aórtica tricúspide, de velos finos no calcificados, los diámetros de la raíz aórtica son: Anillo 20 mm. Senos 26 mm. Unión seno tubular 22 mm. Aorta ascendente tubular 23 mm. El arco aórtico es de calibre normal, con origen convencionales para los troncos supraaórticos, lo que se observan permeables, sin alteraciones parietales, estenosis ni dilataciones. Las arterias coronarias presentan origen convencional, dominancia derecha, sin presentar estenosis, ni dilataciones aneurismáticas. Arteria pulmonar y sus ramas de calibre normal, permeables. Corazón de tamaño conservado. Tráquea y bronquios principales permeables. Pulmones insuflados, sin imagen de condensación ni nódulos. No hay derrame pleural ni pericárdico. No hay adenopatías ni masas mediastínicas. Timo de tamaño normal para la edad.
Impresión diagnóstica: Sin hallazgos de significado patológico.